TC de tórax

Descripción de hallazgos:
Árbol traqueo-bronquial principal permeable. Múltiples nódulos sólidos pulmonares, por lo menos 30, distribuidos de forma aleatoria bilaterales, los mayores de 20 mm de diámetro en el segmento superior del LII y de 18 mm en el segmento superior del LID. Masa de partes blandas supraclavicular y cervical inferior izquierda, de bordes poco definidos, que mide aproximadamente 11 x 7 x 7 cm en sus ejes mayores, presenta un realce tenue y heterogéneo con el uso de medio de contraste, genera desplazamiento de la tráquea, tiroides, esófago y carótida común izquierdas hacia contralateral sin infiltrarlas. La vena yugular izquierda se encuentra infiltrada. El paso del medio de contraste por la vena subclavia izquierda es filiforme a nivel de la masa. La arteria subclavia izquierda está permeable. Imágenes lineales hipodensas en el lumen de la vena yugular interna derecha y en algunas ramas segmentarias arteriales pulmonares de los lóbulos inferiores, que pueden corresponder a flujo enlentecido o a trombos. Una segunda lesión sólida de similares características ubicada en mediastino posterior, que mide aproximadamente 9 x 8 x 5,5 cm en sus ejes mayores, también con tenue realce, desplaza y comprime el bronquio principal derecho, la arteria pulmonar derecha, vena pulmonar inferior derecha y corazón hacia anterior, sin infiltrarlos. También hay extensión hacia la región retrocrural derecha de una masa retroperitoneal, que comprime la aorta descendente. No se observa imágenes de condensación. Superficies pleurales y pericardio sin alteraciones, sin derrame. Corazón de tamaño normal. Grandes vasos mediastínicos de calibre normales. No se observa linfonodos mediastínicos aumentados de tamaño. Esqueleto torácico sin lesiones traumáticas ni infiltrativas evidentes.

Impresión:
Masas neoplásicas infiltrativas supraclavicular izquierda y mediastínica, según lo descrito, junto a múltiples nódulos pulmonares bilaterales, compatibles con implantes secundarios.